Informe de TC de tórax

Hallazgos:
Vía aérea principal permeable. No se observan imágenes de condensación. Pequeños nódulos pulmonares bilaterales menores de 4 mm. Nódulo en vidrio esmerilado apical izquierdo de 5 mm. Imagen quística pulmonar de 9 mm en el segmento posterior del lóbulo superior derecho. No se observa derrame pleural ni neumotórax. Grandes vasos mediastínicos de trayecto y calibre conservados. Placas de ateroma parietales aórticas calcificadas en el arco, aorta descendente y algunas en la raíz aórtica. No se observa compromiso de la aorta ascendente. Corazón de tamaño normal. Extensas calcificaciones en arterias coronarias y en plano valvular aórtico. Linfonodos mediastínicos e hiliares de tamaño normal. Pequeño nódulo hipodenso tiroideo derecho de 7 mm.

Impresión diagnóstica:
Pequeños nódulos pulmonares bilaterales de naturaleza indeterminada. Ateromatosis cálcica aórtica y de arterias coronarias. Pequeño nódulo tiroideo derecho.